TC de tórax
Descripción de hallazgos: Árbol tráqueo-bronquial principal permeable. Presencia de lóbulo de la ázigos como variante anatómica. Pulmones bien insuflados, sin focos de condensación. Nódulo menor de 2 mm en el segmento anterior del lóbulo superior derecho (imagen 54). Nódulo de 3,5 mm en el segmento anterior del lóbulo superior derecho (imagen 74). Nódulo de 3 mm en el segmento anterior del lóbulo superior derecho (imagen 76). Nódulo menor de 2 mm en el segmento posterior del lóbulo superior derecho (imagen 80). Nódulo de 4,5 mm en el segmento medial del lóbulo medio (imagen 81). Nódulo con densidad en vidrio esmerilado de 3 mm en el segmento ápicoposterior del lóbulo superior izquierdo (imagen 40). Nódulo menor a 2 mm en el segmento superior del lóbulo inferior izquierdo (imagen 72). Nódulo menor a 2 mm en el segmento posterior del lóbulo inferior izquierdo (imagen 91). Nódulo menor a 2 mm en el segmento lingular inferior (imagen 117). No se observa derrame pleural. Masa cervical inferior izquierda evaluada en TC de cuello contemporánea. No se observa linfonodos mediastínicos aumentados de tamaño. Corazón de tamaño normal. Grandes vasos mediastínicos de trayecto y calibre normales. Esqueleto torácico sin evidencia de compromiso secundario. Nódulo hipodenso de 21 mm en el lóbulo hepático derecho con tenue realce periférico. Gran masa retroperitoneal parcialmente evaluable, hipodensa, que mide al menos 68 x 95 mm en el plano axial, se extiende cefálicamente hasta el plan diafragmático, la cual rodea la aorta, arteria mesentérica superior, el tronco celíaco y vasos renales.
Impresión: Nódulos pulmonares de naturaleza indeterminada. Pequeño nódulo hepático inespecífico. Masa retroperitoneal con las características descritas posiblemente está en contexto de patología de base y corresponda a conglomerado de linfoadenopatías.